Informe de TC de tórax

Hallazgos:
Se ha retirado catéter de quimioterapia con reservorio en la región pectoral derecha. Árbol traqueobronquial principal permeable. No se observa focos de condensación ni nódulos sospechosos. Superficies pleurales y pericardio sin alteraciones. Corazón de tamaño conservado. Grandes vasos mediastínicos de trayecto y calibre conservados. No se observa linfonodos mediastínicos aumentados de tamaño. Esqueleto torácico sin lesiones infiltrativas evidentes. Disminución de altura del aspecto posterior del cuerpo vertebral T4, presente en exámenes previos.

Impresión:
Control cáncer de recto, sin evidencias de diseminación torácica y sin cambios significativos con respecto a examen previo.